TC de tórax

Hallazgos:
En el territorio vascular pulmonar no se observan defectos de llene que sugieran tromboembolismo. El trombo de la arteria pulmonar mide 26 mm. La relación ventrículo derecho - ventrículo izquierdo es menor de 1. Pericardio normal. La aorta ascendente mide 30 mm y la aorta descendente 22 mm. Linfonodos mediastínicos de tamaño normal. Traquea y bronquios permeables. Engrosamiento difuso de paredes bronquiales en ambos pulmones, algo más destacado en los lóbulos inferiores. Opacidades en vidrio esmerilado de distribución peribronquial y periférica en ambos pulmones, escasos, de distribución parcheada y leve relleno alveolar. Tenues opacidades nodulares peribronquiales en los lóbulos inferiores. Nódulo de 16 mm en el lóbulo superior izquierdo, no calcificado. Circulación colateral venosa en el mediastino anterior. No se observan signos de obstrucción venosa. Disminución de la densidad hepática.

Impresión:
§ Hallazgos sugerentes de neumonía viral. § No se observan signos de tromboembolismo pulmonar. § Nódulo en el lóbulo superior izquierdo de naturaleza indeterminada. Podría corresponder también a un foco inflamatorio a este nivel por lo que se sugiere controlar. § Esteatosis hepática.